Hallazgos:
Examen técnicamente bien realizado con adecuada opacificación de arteria pulmonar y sus ramas. No se identifica defectos de llene es en el árbol arterial pulmonar sugerentes de trombos. Corazón aumentado de tamaño a expensas de las aurículas, especialmente la derecha, con relación VD / VI menor a 1. Moderada cantidad de líquido pericárdico, sin cambios. Calcificaciones en los velos de la válvula aórtica. Aorta de calibre normal. Dilatación del tronco arteria pulmonar, mide 36 mm. Vena cava superior izquierda drenando a seno coronario, que se encuentra dilatado. No se visualiza vena cava superior derecha. Colaterales venosas clínicas. Ha aparecido leve derrame pleural izquierdo. Árbol traqueobronquial principal permeable. Leve dilatación bronquial cilíndrica en los lóbulos inferiores. No se observa focos de condensación. Atelectasias subsegmentaria en ambos lóbulos inferiores. No se identifica linfonodos mediastínicos aumentados de tamaño. Moderada cantidad de líquido peritoneal. Fracturas costales anteriores derechas, con signos de consolidación en evolución. Resto sin cambios.

Impresión diagnóstica:
Examen sin evidencias de tromboembolismo pulmonar. Resto del examen sin cambios.